INFORME DE TC DE TÓRAX
HALLAZGOS: Examen técnicamente adecuado, con buena opacificación de la arteria pulmonar y sus ramas. Defecto de llene en arteria segmentaria para en segmento medial del lóbulo medio. Tronco de la arteria pulmonar de 29 mm de diámetro. Cámaras cardiacas derechas aumentadas de tamaño, con relación VD/VI mayor a 1. Grandes vasos mediastínicos sin alteraciones. Ateromatosis aórtica y coronaria. No se observan linfonodos mediastínicos aumentados de tamaño. Moderado derrame pleural bilateral, mayor a derecha. Se observa derrame pericárdico. Árbol traqueo-bronquial principal permeable. Opacidades en vidrio esmerilado que comprometen todo los lóbulos pulmonares, con mayor compromiso de los lóbulos inferiores, asociado a focos de condensación en la língula y ambos lóbulos inferiores. Esqueleto torácico sin lesiones.
IMPRESIÓN: Tromboembolismo pulmonar agudo de una rama segmentaria del lóbulo medio, con signos de sobrecarga ventricular derecha. Neumonía multifocal con patrón sugerente de COVID-19. Derrame pleural bilateral de moderada cantidad.